INFORME DE TC DE TÓRAX
HALLAZGOS: Árbol traqueobronquial principal permeable. Engrosamiento de las paredes bronquiales. No se observa a focos de condensación. Moderado de enfisema centrolobulillar y paraseptal de predominio en lóbulos superiores. Han aparecido tres pequeños nódulos de 3 mm en los segmentos basal lateral del lóbulo inferior derecho (imagen 195) y basal lateral del lóbulo inferior izquierdo (imágenes 256 y 280). Cicatriz apical derecha, sin cambios. Superficies pleurales del pericardio sin alteraciones. Corazón de tamaño normal. Grandes vasos mediastínicos de trayecto y calibre normales. Ateromatosis cálcica de la aorta torácica de predominio en el segmento ascendente. Linfonodos paratraqueales derechos descritos en exámenes previos miden 6 mm, 5 mm y 8 mm (imágenes 78, 110 y 121), sin cambios. No se observa linfonodos hiliares mayores a 10 mm. No se observa lesiones óseas destructivas.
IMPRESIÓN: Aparición de tres pequeños nódulos pulmonares bilaterales. Linfonodos paratraqueales derechos estables. Moderado enfisema pulmonar.